Descripción de hallazgos: Actualmente no se observa neumotórax. Micronódulos perilinfaticos parcialmente confluentes en lóbulos superiores, sin cambios significativos con respecto a estudio previo. Extenso enfisema centrolobulillar y paraseptal, de predominio en lóbulos superiores, sin cambios significativos El foco de condensación lingular superior ha desaparecido casi en su totalidad en control actual, representado por una opacidad lineal. Grandes vasos mediastínicos de trayecto y calibre normal. Ateromatosis cálcica aórtica Árbol tráqueo-bronquial principal permeable No se observa derrame pleural. No se observa linfonodos mediastínicos aumentados de tamaño. Corazón de tamaño normal. Con algunas calificaciones en arterias coronarias IMRPESIÓN DIAGNÓSTICA: Examen sin evidencia de neumotórax. Desaparición casi total de foco de condensación lingular. Silicosis asociada a enfisema, sin cambios significativos con respecto a estudio previo.